Tomografía computada de tórax

Hallazgos:
Examen técnicamente adecuado, con adecuado nivel de contraste a nivel del tronco arteria pulmonar y sus principales ramas. No se observan defectos de llene sugerentes de trombos en el tronco de la arteria pulmonar ni en sus principales ramas. Relación VD/VI < 1. Dilatación aneurismática de la aorta descendente torácica sin cambios. Corazón de tamaño normal. Superficie pericárdica sin alteración. Ha aparecido derrame pleural bilateral, de cuantía leve. Atelectasias lineales bibasales y signos de impactación mucosa en el bronquio para nivel el segmento basal posterior del LID sin cambios Tubo traqueal a 33 mm de la carina, correctamente posicionado.

Impresión diagnóstica:
Examen sin evidencia de tromboembolismo pulmonar. Derrame pleural bilateral, de leve cuantía. Resto sin cambios.